Informe de TC de tórax
Hallazgos: Tráquea y bronquios principales permeables. Pequeño divertículo traqueal lateral derecho. Densidades reticulares finas focales, asociadas a bronquiolectasias por tracción e imágenes quísticas subpleurales pequeñas, de distribución periférica , sin cambios con respecto a tomografía previa. Nódulo no calcificado de 5 mm en el plano cisural menor a derecha, sin variaciones significativas. Disminución de tamaño de los linfonodos mediastínicos y del hilio derecho. Esófago discretamente dilatado, sin evidente engrosamiento parietal. Corazón de tamaño normal. No observo derrame pericárdico. No observo derrame pleural.
Impresión: Enfermedad pulmonar difusa, de carácter leve, con elementos de fibrosis. Pequeño nódulo pulmonar de aspecto tomográfico indeterminado, sin cambios.